HALLAZGOS: Artefacto de movimiento que degrada la calidad de la imagen. Buena opacificación de la arteria pulmonar y sus ramas. No se observa defectos de llene en el árbol arterial pulmonar sugerente de trombos. Tronco de la arteria pulmonar de 22 mm de diámetro. Restantes vasos del mediastino de calibre normal. Cámaras cardíacas de tamaño conservado, con relación VD/VI menor a 1. Vía aérea principal permeable. No se observa focos de condensación ni nódulos sospechosos. Superficies pleurales lisas. No se observa derrame pleural. No se identifica adenopatías mediastínicas. Esqueleto torácico sin alteraciones.
IMPRESIÓN: Sin evidencias de tromboembolismo pulmonar.